Hallazgos:
Árbol traqueo- bronquial principal permeable. Secreciones a nivel de la tráquea. No se observa focos de condensación ni nódulos sospechosos. Superficies pleurales y pericardio sin alteraciones. Corazón de tamaño normal. Grandes vasos mediastínicos de trayecto y calibre normal. No se observan adenopatías mediastínicas. Esqueleto torácico sin lesiones traumáticas ni destructivas.

Impresión:
Examen sin evidencia de diseminación intratorácica.